TC de tórax
Hallazgos: Aorta torácica de calibre y trayecto conservado en todos sus segmentos. No se observan imágenes sugerentes de hematoma intramural, disección ni ulcera penetrante. Las medidas de la aorta son: · Anillo valvular 22mm · Senos valvulares 31mm · Unión sinotubular 25mm · Aorta ascendente 27mm · Arco aórtico 22mm · Aorta descendente 23mm Tronco de la arteria pulmonar de 29 mm de diámetro, mayor al diámetro de la aorta ascendente. Corazón de tamaño normal. Calcificaciones en arterias coronarias y stent en arteria coronaria descendente anterior. Pericardio sin alteraciones. Vía aérea principal permeable. Septos interlobulillares engrosados y opacidades pulmonares en vidrio esmerilado de distribución en parche, de predominio peribroncovascular, en lóbulo medio y lóbulos inferiores.. Leve derrame pleural a derecha y laminar a izquierda. Linfonodos cervicales inferiores, mediastínicos e hiliares bilaterales aumentados de tamaño, los mayores a nivel subcarinal, paratraqueal inferior derecho e hiliares de hasta 12 mm. Esqueleto torácico sin lesiones. Incidentalmente se observa litiasis renal bilateral de hasta 4mm en el riñón derecho.
Impresión: Sin signos de disección. Opacidades parenquimatosas en vidrio esmerilado bilaterales de similar extensión que en estudio previo sugerentes de edema . Leve derrame pleural a derecha y laminar a izquierda. Adenopatías mediastínicas e hiliares bilaterales. Ateromatosis cálcica de arterias coronarias, con stent en arteria descendente anterior. Nefrolitiasis derecha no obstructiva.